DESCRIPCIÓN DE HALLAZGOS:
Catéter de quimioterapia en region pectoral izquierda, entra por vía subclavia izquierda y su extremo distal se ubica en vana cava superior. Árbol tráqueo-bronquial principal permeable. Grandes vasos mediastínicos de trayecto y calibre normal. Pulmones bien insuflados. Masa densa de 5.1 x 3.4 cm, (medía 6.4 x 4.4 cm) de bordes lobulados y espiculados, con áreas de necrosis e impactación mucosa, ubicada en segmento posterior del lóbulo superior derecho, adosada a pared torácica, con invasión de la pared. Múltiples imágenes de enfisema paraseptal y centroacinar difusas bilateral. Fibrosis en los lóbulos inferiores. Linfonodos mediastínicos sin variación. Corazón de tamaño normal. Gran hernia de hiato con gran parte del estómago en el tórax. No se observan lesiones óseas.

IMPRESIÓN DIAGNÓSTICA:
Neoplasia pulmonar de lóbulo superior derecho con disminución de tamaño respecto a examen previo, persistiendo invasion a pared toráxica. Enfisema.pulmonar difuso y fibrosis Hernia del hiato.